TC de tórax
Descripción de hallazgos: Artefacto por movimiento respiratorio y adquisición en espiración, que disminuye la calidad de imagen. Adecuado contraste de la arteria pulmonar y sus ramas, no se observa defectos de llenado sugerentes de trombos agudos ni crónicos. Tronco de la arteria pulmonar muy dilatado, mide 37 mm, las ramas lobares están también dilatadas y luego disminuyen de calibre hacia distal. Cámaras cardíacas derechas muy aumentadas de tamaño, con rectificación del septo interventricular y abombamiento hacia la izquierda del septo interauricular. No se observa derrame pericárdico. Calcificaciones del anillo mitral y de los velos de la válvula aórtica. Acentuada dilatación de la vena cava inferior y de las venas suprahepáticas. Aorta torácica permeable y de calibre normal, con placas de ateroma parietales algunas calcificadas. No se observaron adenopatías. Linfonodos calcificados mediastínicos. Derrame pleural derecho moderado e izquierdo leve. Vía aérea principal permeable. Atelectasias en banda en la língula y LII y atelectasias redondas en el lóbulo medio y língula. No se observa condensaciones ni nódulos de carácter sospechoso. Marcapasos en región pectoral izquierda, con extremo de electrodos en orejuela derecha y en tercio apical del VD. No se observa lesiones óseas de carácter agresivo. Hígado con aumento de tamaño del lóbulo izquierdo y bordes romos. Leve a moderada cantidad de líquido libre peritoneal perihepático y periesplénico. Signos de edema del tejido adiposo subcutáneo de la pared toracoabdominal, mayor en el hemicuerpo izquierdo.
Impresión: Sin evidencia tromboembolismo pulmonar. Signos de hipertensión pulmonar. Derrame pleural moderado derecho y leve a izquierda. Atelectasias redondas en LM y LID. Signos de daño hepático crónico y leve a moderada ascitis.